Descripción de hallazgos: Árbol traqueo-bronquial principal permeable. Pulmones adecuadamente insuflados, sin imágenes de nódulos. Leve derrame pleural bilateral, algo mayor a izquierda, asociado a atelectasia pasiva de los segmentos basales posteriores izquierdo y segmento superior del LII. Moderado derrame pericárdico, de leve mayor cuantía respecto a angioTC de Mayo 2014. Corazón de tamaño aumentado. Grandes vasos mediastínicos de trayecto y calibre normales. No se observan linfonodos mediastínicos aumentados de tamaño. Esqueleto torácico sin lesiones.
Impresión: Moderado derrame pericardico, de leve mayor cuantia respecto a angioTC de mayo 2014. Leve derrame pleural bilateral, algo mayor a izquierda, asociado a atelectasia pasiva adyacente.